TC de tórax
Hallazgos: Tráquea y bronquios principales permeables. No se observan signos de hemorragia ni enfisema mediastínico. Tenue opacidad en vidrio esmerilado en el lóbulo inferior izquierdo compatible con contusión pulmonar. No se observa derrame pleural ni neumotórax. Grandes vasos de configuración y calibre normal. Corazón de tamaño conservado.
Impresión: Hallazgos compatibles con contusión pulmonar izquierda.